Informe de TC de tórax

Descripción de hallazgos:
Árbol traqueo-bronquial principal permeable. Pulmones hiperinsuflados, presenta moderado enfisema centrolobulillar bilateral sin imágenes de condensación ni nódulos. Bandas atelectásicas subsegmentarias bibasales. Superficies pleurales y pericardio sin alteraciones. Corazón de tamaño normal. Se observa origen común del tronco braquiocefálico derecho y la arteria carótida común izquierda. Ateromatosis del cayado aórtico y en el origen de la arteria subclavia izquierda. No se observan calcificaciones parietales en la región tubular de la aorta ascendente Calcificaciones coronarias bilaterales. No se observan linfonodos mediastínicos aumentados de tamaño. Esqueleto torácico sin lesiones traumáticas ni infiltrativas evidentes.

Impresión:
Enfisema centrolobulillar. Ateromatosis coronaria y del cayado aórtico. Origen común de tronco braquiocefálico y arteria carótida común izquierda.